HALLAZGOS: Vía aérea principal permeable. No se observa focos de condensación ni nódulos pulmonares de carácter sospechoso. No se identifica derrame pleural. Superficie pleural lisa. Grandes vasos mediastínicos permeables y de calibre normal. Reservorio de quimioterapia subcutáneo pectoral izquierdo, con extremo distal de catéter en vena cava superior. Corazón de tamaño normal, no se observa derrame pericárdico. No se identifica adenopatías. Leve enfisema de partes blandas en la pared torácica anteroinferior izquierda, en relación a entrada de catéter. No se observa lesiones óseas traumáticas o infiltrativas.
IMPRESIÓN DIAGNÓSTICA: Sin evidencias de diseminación secundaria.